TC de tórax
Hallazgos: Árbol traqueo-bronquial principal permeable. Pulmones adecuadamente insuflados, sin imágenes de condensación ni nódulos. Superficies pleurales y pericardio sin alteraciones. Corazón de tamaño normal. Grandes vasos mediastínicos de trayecto y calibre normales. Calcificaciones parietales en arco aórtico. No se observan linfonodos mediastínicos aumentados de tamaño. Fracturas recientes,no desplazadas, del aspecto posteromedial , en el cuello, de 1° costilla derecha y tercio medio de 3° costilla derecha. Fracturas antiguas del 2° al 5° arcos costales derechos, consolidadas.
Impresión: Fracturas costales derechas.